TC DE TÓRAX
HALLAZGOS: Se cuenta con examen previo de mayo 2010 para comparar. Todos los nódulos pulmonares visibles en dicho examen han disminuido de tamaño. No han aparecido nuevos nódulos pulmonares, masas ni focos de condensación. Nódulo pulmonar calcificado de 6 mm en la língula, sin cambios. No hay cambios respecto del compromiso intersticial difuso, de patrón no UIP, descrito previamente, caracterizado por leve distorsión de la arquitectura, con presencia de áreas de reticulación, bronquiectasias y bronquiolectasias por tracción, asociado a tenues opacidades en vidrio esmerilado, de predominio hacia las bases pulmonares. Tráquea y bronquios fuentes de trayecto y calibre conservado, permeables. Corazón de tamaño normal. Grandes vasos de calibre normal. Leve ateromatosis cálcica aorto-coronaria. No se observan linfonodos mediastínicos, hiliares ni axilares mayores de 10 mm. No hay signos de derrame pleural. No se evidencian lesiones óseas.
IMPRESIÓN: Enfermedad pulmonar intersticial con patrón no UIP.